HALLAZGOS: Árbol traqueo-bronquial principal permeable. Divertículo traqueal posterolateral derecho de 3 cm. Bronquiectasias cilíndricas en lóbulo medio, el que presenta leve disminución de volumen. Pulmones sin imágenes de condensación. Mínimo engrosamiento septal intralobulillar en el segmento basal anterior del lóbulo inferior derecho, inespecífico. Nódulo casi completamente calcificado de 9 mm en segmento anterior del lóbulo inferior derecho (imagen 200). No se observa nódulos de aspecto sospechoso. Superficies pleurales y pericardio sin alteraciones. Corazón de tamaño normal. Grandes vasos mediastínicos de trayecto y calibre normales. Placas de ateroma parcialmente calcificadas aórticas y en arteria subclavia izquierda. Linfonodo paratraqueal superior derecho calcificado. Esqueleto torácico sin lesiones traumáticas ni infiltrativas evidentes. Colelitiasis. Cicatrices renales e imágenes calcificadas en la pelvis renal izquierda. Pequeño quiste de cortical renal derecho. No se observa hidronefrosis.
IMPRESIÓN DIAGNÓSTICA: Nódulo pulmonar derecho benigno (no requiere seguimiento). Bronquiectasias aisladas en lóbulo medio. Ateromatosis aórtica. Colelitiasis. Cicatriz renal y nefrolitiasis a izquierda, no obstructiva.